Descripción de hallazgos:
Árbol tráqueo bronquial principal permeable. Pulmones poco insuflados. Elevación de hemidiafragma izquierdo, sugerente de parálisis diafragmática. Atelectasia pasiva parcial de ambos lóbulos inferiores. Leve a moderado derrame pleural izquierdo, no se demostró realce de las hojas pleurales. Leve derrame pericárdico. Cardiomegalia a expensas de cavidades derechas. Tronco de la arteria mide 34 mm de diámetro transverso, la aorta ascendente mide 35 mm en el mismo plano. Dilatación aneurismática de hasta 31 mm de configuración sacular a nivel del tercio proximal de la aorta descendente, sin evidenciar trombos ni alteraciones parietales. Tortuosidad de ambas arterias carótida, aorta descendente y tronco braquiocelico derecho. Extensas placas de ateroma parcialmente calcificadas aorticas y en vasos supraaórticos. No se observan linfonodos mediastínicos aumentados de tamaño. No se evidencian lesiones óseas traumáticas ni infiltrativas. Desviación escoliotica dorso lumbar de convexidad a derecha y marcada hipercifosis dorsal. Ausencia de los dos tercios proximales de la clavícula izquierda con extensiva calcificaciones en dicha zona. Prótesis mamaria izquierda calcificada.

Impresión:
Elevación del hemidiafragma izquierdo, derrame pleural izquierdo. Atelectasia pasiva de ambos lóbulos inferiores mayor a izquierda. Signos de hipertensión pulmonar, dilatación del VD. Aneurisma no complicado del itsmo aórtico.